Tomografía computada de tórax
Hallazgos: Examen técnicamente adecuado, con buena opacificación de la arteria pulmonar y sus ramas. No se observan defectos de llene en el árbol arterial pulmonar compatibles con trombos. Tronco de la arteria pulmonar de 29 mm de diámetro. Cámaras cardiacas de tamaño conservado, con relación VD/VI < 1. Ateromatosis cálcica aórtica y coronaria. Linfonodos supraclaviculares, mediastínicos prevasculares, paracardiacos, subaórticos, paratraqueales inferiores derechas, subcarinales y retrocrurales derechos, el mayor de ellos paratraqueal derecho de 16 mm. Superficies pleurales y pericardio sin alteraciones. Árbol traqueo-bronquial principal permeable. Leve engrosamiento del intersticio axial bilateral, asociado a discreto engrosamiento septal y a tenue vidrio esmerilado, que se intensifica hacia las bases. Atelectasia pasivas subsegmentarias, de ambos lóbulos inferiores. Algunas áreas de enfisema centrolobulillar. Derrame pleural bilateral, de mayor cuantía a derecha. Pequeña lesiones óseas líticas en los cuerpos vertebrales T10 inespecífica. Nódulo tiroideo izquierdo parcialmente calcificado de 8 mm. Incientalmente se observa bazo aumentado de tamaño, mide hasta 14.6 cms.
Impresión: Examen sin evidencias de tromboembolismo pulmonar. Derrame pleural bilateral, de mayor cuantía a izquierda. Adenopatías mediastínicas. Tenue patrón intersticial pulmonar bilateral, inespecífico. Mínimo enfisema pulmonar. Nódulo tiroideo izquierdo. Esplenomegalia. Ateromatosis cálcica aórtica y de arterias coronarias.